TC de tórax
Hallazgos: Examen técnicamente adecuado, con buena opacificación de la arteria pulmonar y sus ramas. No se observan defectos de llene en el árbol arterial pulmonar compatibles con trombos. Tronco de la arteria pulmonar de 24 mm de diámetro. Cámaras cardiacas de tamaño conservado, con relación VD/VI < 1. No se observa derrame pericárdico. Grandes vasos mediastínicos sin alteraciones. Múltiples adenopatías mediastínicas que forman conglomerados, los mayores a nivel paratraqueal inferior derecho de 55 mm y subcarinal de 51 mm. Adenopatias hiliares bilaterales. Moderado derrame pleural bilateral, asociado a atelectasia de los segmentos basales posteriores de los lóbulos inferiores. Árbol traqueo-bronquial principal permeable. Pulmones adecuadamente insuflados, sin imágenes de condensación ni nódulos. Imagen esclerótica de contornos definidos, de 8 mm, en el aspecto lateral izquierdo del cuerpo vertebral T8, que impresiona corresponder a un islote de condensación.
Impresión: Examen sin evidencias de tromboembolismo pulmonar. Múltiples adenopatías hiliares y mediastínicas, que forman conglomerados, en concordancia con el diagnóstico de referencia. Moderado derrame pleural bilateral.